Descripción de hallazgos:
Árbol traqueo-bronquial principal permeable. Foco de condensación que compromete los segmentos basal posterior, parte del basal medial y superior del lóbulo inferior derecho. Finas bandas atelectásicas basales izquierdas. No se observa derrame pleural ni pericárdico. Corazón de tamaño normal. Grandes vasos mediastínicos de trayecto y calibre normales, con placas ateromatosas en la aorta y en vasos supraaórticos. Adenopatías paratraqueales inferiores, subcarinales e hiliares derechas de hasta 12 mm, posiblemente reactivas. Esqueleto torácico sin lesiones.

Impresión:
Foco de condensación basal derecho. Adenopatías mediastínicas, posiblemente reactivas. Ateromatosis aórtica y de vasos supraaórticos.